Informe de TC de tórax
Descripción de hallazgos: Banda lineal de aspecto atelectásico subsegmentario basal izquierdo. No se observan focos de condensación ni nódulos. Tráquea y bronquios permeables y de calibre normal. Grandes vasos de configuración y calibre conservado. Corazón de tamaño normal. No se observan linfonodos hiliares o mediastínicos aumentados de tamaño.
Impresión diagnóstica: Examen sin hallazgos significativos.